INFORME DE TC DE TÓRAX
DESCRIPCIÓN DE HALLAZGOS: Examen técnicamente adecuado, con buena opacificación de la arteria pulmonar y sus ramas. No se observan defectos de llene el árbol arterial pulmonar compatibles con trombos agudos. Persiste la imagen de trombo en la bifurcación de la arteria interlobar, previamente descrito. Tronco de la arteria pulmonar de calibre normal. Cámaras cardiacas de tamaño conservado. Relación VD / VI menor a 1. Placas calcificadas parietales aortocoronarias y de vasos supraaórticos. Se observan adenopatías mediastínicas paratraqueal inferior derechas, hiliares y subcarinales, de hasta 11 mm de menor tamaño que en examen del 28 de enero de 2015 (la paratraqueal inferior derecha medía 16 mm). No se observa derrame pleural ni pericárdico. Árbol tráqueo bronquial permeable. Persisten múltiples imágenes nodulares sólidas, algunas que presentan un centro hipodenso, que impresionan de similar número y tamaño que en examen anterior y que tampoco muestran cambios significativos respecto a TC de enero. Engrosamiento septal y vidrio esmerilado bilateral, sin cambios. Pequeñas imágenes quísticas parenquimatosas bilaterales, aisladas, ya descritas. Esqueleto torácico sin lesiones óseas de carácter agresivo. Reservorio subcutáneo de quimioterapia con extremo distal en la vena innominada, sin cambios.
IMPRESIÓN DIAGNÓSTICA: Examen sin evidencias de tromboembolismo pulmonar agudo. Signos de tromboembolismo pulmonar crónico derecho, sin cambios. Nódulos pulmonares bilaterales compatibles con implantes secundarios, sin cambios significativos. Leve disminución de tamaño de las adenopatías mediastínicas respecto a enero de 2015. Ateromatosis aorto-coronaria y vasos supra aórticos.